Tomografía computada de tórax
Hallazgos: Examen con leve artefacto por movimiento respiratorio. Se logra adecuada concentración de medio de contraste en el tronco de la arteria pulmonar. No se observa defectos de llene arteriales pulmonares sugerentes de trombos. La arteria pulmonar presenta un calibre normal, mide aproximadamente 25 mm. El resto de los grandes vasos mediastínicos son de trayecto y calibre normales, con ateromatosis aórtica en arco y aorta descendente. Ateromatosis de arterias coronarias. Aumento de tamaño del ventrículo izquierdo, con adelgazamiento y dilatación aneurismática de la región apical e imagen densa lineal miocárdica apical, compatible con calcificación. Relación ventrículo derecho/ventrículo izquierdo menor a 1. No se observa derrame pericárdico. No se observan linfonodos mediastínicos aumentados de tamaño. Linfonodo calcificado hiliar izquierdo. No se observa derrame pleural. Árbol traqueobronquial principal permeable. Engrosamiento de las paredes bronquiales de los lóbulos inferiores. Pulmones sin imágenes sugerentes de condensación ni nódulos mayores de 4 mm. Fenómenos atelectásicos en los lóbulos inferiores, especialmente a derecha. Menor densidad pulmonar en los lóbulos inferiores, con disminución del número de las estructuras vasculares. Destaca gran dilatación esofágica principalmente a nivel del tercio inferior con contenido intraluminal. En cortes abdominales se observa aerobilia. Esqueleto óseo sin alteraciones evidentes.
Impresión: Examen sin evidencias de tromboembolismo pulmonar. Hallazgos compatibles con secuelas de infarto anteroseptoapical del VI. Ateromatosis aorto-coronaria. Signos de bronquiolitis constrictiva en lóbulos inferiores. Dilatación esofágica. Aerobilia.